Descripción de hallazgos: Examen técnicamente adecuado, con buena opacificación de la arteria pulmonar y sus ramas. No se observan defectos de llene en el árbol arterial pulmonar compatibles con trombos. Tronco de la arteria pulmonar de 29 mm de diámetro. Cámaras cardiacas con relación VD/VI < 1. Grandes vasos mediastínicos de calibre normal. Ateromatosis de la aorta y vasos supraaórticos. No se observan linfonodos mediastínicos aumentados de tamaño. Superficies pleurales y pericardio sin alteraciones. Árbol traqueo-bronquial principal permeable. Pulmones sin imágenes de condensación ni nódulos mayores de 4 mm. Enfisema paraseptal, algunas bronquiectasias basales derechas y finas atelectasias subsegmentarias de predominio bibasal. Esqueleto torácico sin lesiones traumáticas ni infiltrativas evidentes.
Impresión diagnóstica: Examen sin evidencias de tromboembolismo pulmonar. Enfisema paraseptal bibasal y algunas bronquiectasias basales derechas. Ateromatosis de la aorta torácica y sus ramas principales.